Informe de TC de tórax

Antecedentes clínicos:
Silicosis.

Descripción de hallazgos:
Vía aérea principal permeable. No se observan focos de condensación pulmonar. Múltiples micronódulos centrolobulillares e intersticiales, algunos de ellos calcificados, que comprometen todos los lóbulos pulmonares con predominio en los lóbulos superiores. Nódulo pulmonar sólido de 6 mm en segmento lingular superior (imagen 156). nódulo de 5 mm calcificado en segmento anterior del lóbulo superior izquierdo (imagen 125), no se observan otros nódulos pulmonares mayores 5 mm de diámetro. no se observan masas pulmonares Corazón de tamaño normal. Pericardio fino. No se observa derrame pleural Pequeñas pseudopleurales bilaterales focales. Los grandes vasos mediastínicos de calibre trayecto normales. Tronco de la arteria pulmonar de 26 mm de diámetro. Ateromatosis aórtico coronario. Linfonodos mediastínicos aumentado de tamaño subcarinal de 13 mm, paratraqueales derecho de 15 mm y hiliar izquierdo de 13 mm. Espondilosis dorsal. No se observan lesiones óseas traumáticas ni destructivas en el esqueleto torácico.

Impresión:
Los hallazgos descritos junto con el contexto clínico son compatibles con silicosis. Nódulo pulmonar sólido en la língula inespecífico. Ateromatosis aorto-coronaria.